TC de tórax

Hallazgos:
Árbol traqueo-bronquial principal permeable. Pulmones bien insuflados. No observo focos de condensación ni nódulos. No observo engrosamiento pleurales ni derrame pleural. Grandes vasos mediastínicos de trayecto y calibre normales. Corazón de tamaño normal. No observo engrosamientos pericárdicos. No observo linfonodos mediastínicos o hiliares de tamaño aumentado. Esqueleto torácico sin evidencia de lesiones óseas traumáticas ni destructivas.

Impresión:
TC de tórax sin evidencia de diseminación.